TC de tórax
Antecedentes clínicos de esclerodermia localizada. Tos crónica. Obs EPID. Hallazgos. Tráquea y bronquios de calibre normal, permeables. No se identifica enfermedad pulmonar intersticial ni áreas de vidrio esmerilado. No hay evidencias de condensación. Granuloma calcificado residual en língula. Banda lineal parenquimatosa cicatricial ápice pulmonar derecho. No se identifica derrame pleural. Corazón de tamaño y configuración normales. Arteria pulmonar de calibre normal. Aorta de calibre y trayecto normales, con placas de ateroma en el cayado parcialmente calcificadas y en aorta torácica descendente. Placa de ateroma hipodensa de bordes irregulares en origen de arteria subclavia izquierda que determina estenosis significativa en segmento proximal. Leve ateromatosis en origen de restantes tronco vasculares supraaórticos. No se identifican adenopatías en mediastino. Linfonodo calcificado subcarinal y en hilio pulmonar izquierdo. Pared del tórax sin alteraciones. No se identifican lesiones óseas.
Impresión: Examen sin evidencias de enfermedad pulmonar intersticial . Ateromatosis aórtica y de troncos vasculares supraaórticos, con estenosis significativa en origen de arteria subclavia izquierda.